Tomografía computada de tórax

Hallazgos:
Arbol traqueobronquial principal permeable. Grandes vasos mediastínicos de trayecto y calibre normal. Ateromatosis aórtica y de arterias coronarias. Pulmones insuflados, con masa periferica de amplia base pleural, de 5,2 cm que compromete predominantemente el segmento lateral del lóbulo inferior izquierdo asociado a un pequeño foco de condensación adyacente. Numerosos nodulos pulmonares bilaterales , los de mayor tamaño corresponden a un nodulo central de 14 mm en el hilio pulmonar izquierdo y un nódulo de 7 mm en el segmento lateral del lóbulo inferior derecho. Severo enfisema septal y centrolobulillar. No se observa derrame pleural ni neumotórax. Múltiples adenopatías mediastínicas paratraqueales, en ventana aortopulmonar, subcarinal e hiliares bilaterales la mayor de ellas de 17 mm hiliares contralaterales. Corazón de tamaño normal. No se observa derrame pericárdico. Espondilosis dorsal. Glándulas suprarenales normales.

Impresión:
Masa pulmonar en el lóbulo inferior izquierdo de aspecto neoplásico con múltiples implantes pulmonares bilaterales y compromiso nodal mediastínico e hiliar bilateral. Moderado a severo enfisema pulmonar.